Hallazgos:
Árbol traqueo-bronquial principal permeable. Pulmones adecuadamente insuflados, sin imágenes de condensación. Algunos nódulos de 2 mm calcificados en el pulmón derecho, benignos. No se observa nódulos sospechosos. Superficies pleurales y pericardio sin alteraciones. Corazón de tamaño normal. Grandes vasos mediastínicos de trayecto y calibre normales. No se observan linfonodos mediastínicos aumentados de tamaño. Esqueleto torácico sin lesiones traumáticas ni infiltrativas evidentes. Gruesa calcificación mamaria derecha. Pequeñas hernias diafragmáticas posteriores bilaterales con contenido adiposo.

Impresión diagnóstica:
Examen sin hallazgos patológicos.